Tomografía computada de tórax
Descripción de hallazgos: Anillo valvular aórtico y porción sinusal de tamaño conservado. Aorta torácica en sus segmentos ascendente y arco aórtico, presenta calibre conservado sin áreas de estenosis, defectos de llene ni flap de disección. En la aorta descendente torácica distal se observa disección localizada asociada a una rotura intimal de unos 15 mm y dilatación focal a la altura de D9, actualmente con disminución de grosor y densidad del componente hemático intramural presente en estudio del 13/02/2019. Segmento Medida (mm) Anillo valvular aórtico 28 x 14 Porción sinusal 29 x 30 x 31 Unión sino-tubular 31 x 31 Aorta ascendente proximal 34 x 35 Aorta ascendente distal 28 x 29 Arco aórtico transverso 28 x 26 Arco aórtico distal 27 x 26 Istmo 25 x 26 Aorta descendente 26 x 26 Aorta pre dilatación 27 x 26 Aorta dilatación diámetro máximo 30 x 26 Aorta post dilatación 25 x 23 Troncos supraaórticos presenta secuencia origen convencional, esto se aprecian permeables, sin disección ni aneurismas. Tronco de la arteria pulmonar de 28 mm de diámetro. Corazón de tamaño normal. Linfonodos mediastínicos de tamaño normal. Superficies pleurales y pericardio sin alteraciones. Árbol traqueo-bronquial principal permeable. Pulmones adecuadamente insuflados, sin imágenes de condensación ni nódulos. Esqueleto torácico sin lesiones destructivas. Hemangioma del cuerpo vertebral D10. Nódulo sólido delimitado en mediastino prevascular de 11 mm de diámetro, que en retrospectiva no ha crecido significativamente desde año 2011. Timo con transformación adiposa esperable.
Impresión diagnóstica: Disección localizada asociada a dilatación de la aorta descendente torácica. Resolución del componente de hematoma intramural con respecto a estudio precedente. Nódulo sólido de mediastino prevascular sin caracteres de agresividad local.